Tomografía computada de tórax

Hallazgos:
Tráquea y bronquios permeables. No han aparecido focos de condensación. Persiste un compromiso intersticial de predominio basal bilateral caracterizado por vidrio esmerilado y retículo mayor en las regiones posteriores de los lóbulos inferiores, similar al estudio anterior, sin embargo con leve mayor extensión y densidad. No se ha desarrollado panalización. Pequeñas calcificaciones subpleurales bilaterales sin cambios. No se observa derrame pleural. Aorta torácica y arteria pulmonar de calibre conservado. Corazón de tamaño normal. Vía venosa con extremo en vena cava superior. Disminución de calibre de la vena yugular externa izquierda distal. No se observan adenopatías mediastínicas o hiliares. Linfonodos cervicales inferiores y axilares normales. Estructura ósea sin lesiones destructivas o infiltrativas.

Impresión:
Examen sin hallazgos sugerentes de recidiva de su enfermedad en el tórax. Enfermedad pulmonar intersticial con signos de leve progresión al comparar con estudios previos.